INFORME DE TC DE TÓRAX

DESCRIPCIÓN DE HALLAZGOS:
Vía aérea principal permeable. Leve dilatación cilíndrica bronquial de los lóbulos inferiores. No se observa focos de condensación. Nódulo sólido de 7 mm en el segmento apicoposterior de lóbulo superior izquierdo. Tenue vidrio esmerilado periférico bilateral, acompañado de mínimo retículo, algo mayor en los lóbulos inferiores. No se observa derrame pleural. Grandes vasos mediastínicos de calibre normal. Calcificaciones parietales aórticas y en troncos supraaórticos. Corazón de tamaño normal. Calcificación del anillo mitral. No se observa derrame pericárdico. Linfonodo paracardíaco derecho aumentado de tamaño, mide 7 mm. No se observa lesiones óseas destructivas.

IMPRESIÓN DIAGNÓSTICA:
Nódulo pulmonar de lóbulo superior izquierdo, de naturaleza indeterminada. Pequeña adenopatía paracardíaca derecha. Ateromatosis aórtica. Mínimo vidrio esmerilado y retículo subpleural bilateral, sugerentes de enfermedad pulmonar difusa inicial.